Tomografía computada de tórax
Descripción de hallazgos: Árbol traqueobronquial permeable. Pulmones sin imágenes de condensación ni nódulos sospechosos. Pequeño nódulo calcificado de 2 mm en segmento apicoposterior de lóbulo superior izquierdo, benigno. Trazas de enfisema centroacinar. Superficies pleurales y pericardio sin alteraciones. Corazón de tamaño conservado Grandes vasos mediastínicos de calibre conservado. Ateromatosis cálcica aórtica. No se observa linfonodos mediastínicos aumentados de tamaño. Esqueleto torácico sin lesiones óseas destructivas. Espondilosis dorsal. Pequeños nódulos hipodensos tiroideos bilaterales.
Impresión: Sin evidencia de diseminación torácica. Ateromatosis aórtica. Nódulos tiroideos.